Informe de TC de tórax

Hallazgos:
Vía aérea principal permeable. Vidrio esmerilado bilateral en todos los lóbulos pulmonares, algunos peribroncovasculares y otros periféricos con leve predominio en las regiones medias y superiores. Escasas opacidades de relleno alveolar. El patrón de opacidades es distinto a las que estaban presentes en exámenes de febrero. No se observan signos de fibrosis. Mínimo engrosamiento septal liso de predominio basal derecho. Derrame pleural derecho de moderada cuantía con atelectasia parcial del lóbulo inferior derecho y derrame pleural izquierdo de menor cuantía, ambos sin signos de loculación. Corazón aumentado de tamaño. Sin derrame pericárdico. Grandes vasos mediastínicos de trayecto normal. Tronco de arteria pulmonar de 31 mm. No identifico adenopatías mediastínicas. Adenopatías axilares sin cambios. Esqueleto torácico sin lesiones agresivas. Signos de daño hepático crónico e hipertensión portal con moderada a severa ascitis. Cambios postquirúrgicos de gastrectomía con anastomosis permeable. Clips metálicos en lecho vesicular. Catéter reservorio pectoral izquierdo y vía venosa central derecha con extremos distales en unión cavo-atrial. Edema de partes blandas de la pared torácica.

Impresión diagnóstica:
Opacidades en vidrio esmerilado y escasos focos de relleno alveolar inespecíficos, de aspecto inflamatorio. Derrame pleural bilateral moderado, mayor a derecha. Cirrosis hepática con moderada-severa ascitis.